Tomografía computada de tórax
Hallazgos: Árbol traqueo bronquial principal permeable. No se observan focos de condensación. Los nódulos pulmonares del lóbulo superior derecho miden actualmente 3 mm (imagen 44) y 4 mm (imagen 73), sin cambios significativos respecto a estudio previo. En el segmento ápico-posterior del lóbulo superior izquierdo persisten los 3 nódulos anteriormente descritos, de 8 mm (imagen 27), 7 y 8 mm (imagen 30), con bordes espiculados, sin variación significativa. No han aparecido nuevos nódulos. Las opacidades reticulares asociadas a broquielectasias de los segmentos basal posterior y lateral del lóbulo inferior derecho se mantienen sin cambios. No se observa áreas de panalización. Corazón de tamaño normal. No se observa engrosamiento ni derrame pericárdico. Dilatación de la aorta ascendente, hasta 40 mm, sin cambios. Resto de los grandes vasos mediastínicos de calibre conservado. No se observa engrosamiento ni derrame pleural. No se observa linfonodos mediastínicos ni hiliares aumentados de tamaño. El engrosamiento del hemidiafragma izquierdo persiste sin cambios significativos. Esqueleto torácico sin evidencia de lesión ósea traumática ni destructiva.
Impresión diagnóstica: Nódulos pulmonares bilaterales de naturaleza indeterminada, sin cambios significativos respecto a examen previo. Engrosamiento de diafragma izquierdo, sin variación.